TC de tórax
Hallazgos: Árbol traqueo-bronquial principal permeable. Pulmones sin imágenes de condensación ni nódulos de aspecto sospechoso. No se observa derrame pleural ni neumotórax. Corazón de tamaño normal. No se identifica derrame pericárdico. Grandes vasos mediastínicos de trayecto y calibre normales. Ateromatosis parcialmente calcificada aórtica y de vasos supraaórticos, con mayor compromiso de origen de arteria subclavia izquierda. No se observa linfonodos mediastínicos aumentados de tamaño. Engrosamiento parietal concéntrico del tercio distal del esófago, sin masas asociadas ni alteración del tejido adiposo circundante. Hernia hiatal por deslizamiento, con fondo gástrico ascendido al tórax. Esqueleto torácico sin lesiones traumáticas ni infiltrativas evidentes. Pequeña hernia diafragmática posterior izquierda conteniendo tejido adiposo.
Impresión: Engrosamiento parietal del esófago distal. Hernia hiatal. Ateromatosis aórtica y de vasos supraaórticos.